Informe de TC de tórax

Hallazgos:
Árbol traqueo-bronquial principal permeable. No se observan imágenes de condensación ni nódulos mayores de 5 mm. No se observa derrame pleural ni pericárdico. Corazón de tamaño normal. Grandes vasos mediastínicos de calibre normal. Vasos supraaórticos de trayecto tortuoso. Placas de calcio en arterias coronarias. No se observan linfonodos mediastínicos aumentados de tamaño o adenopatías periesofágicas Pequeña hernia hiatal por deslizamiento. Leve engrosamiento asimétrico en la unión gastroesofágica. Nódulo tiroideo izquierdo de 14 mm. Esqueleto torácico sin lesiones infiltrativas evidentes. Hernia diafragmática posterior derecha con contenido adiposo.

Impresión:
Examen sin evidencias de diseminación intratorácica.